Tomografía computada de tórax

Descripción de hallazgos:
Árbol tráqueo-bronquial principal permeable. Pulmones adecuadamente insuflados. Se identifican focos de opacidad en vidrio esmerilado, parcheadas, bilaterales, de distribución predominante peribronquial, las más significativas en ambos lóbulos superiores y en lóbulo inferior derecho. No se observan nódulos pulmonares de aspecto sospechoso. Superficies pleurales y pericardio sin alteraciones. Grandes vasos mediastínicos de trayecto y calibre normales. Corazón de tamaño normal. No se identifican adenopatías mediastínicas ni hiliares. Tejido tímico en mediastino anterior. Esqueleto torácico sin lesiones destructivas evidentes.

Impresión diagnóstica:
Opacidades en vidrio esmerilado bilateral que pueden corresponder a un proceso inflamatorio-infeccioso o menos posiblemente a pequeños focos de hemorragia alveolar. Correlacionar con clínica.